TOMOGRAFÍA COMPUTADA DE TÓRAX

HALLAZGOS:
Tráquea y bronquios principales permeables. Traqueocele posterolateral derecho de 10 mm. Bronquiectasias de aspecto varicoso y engrosamiento de las paredes del segmento lateral del lóbulo medio, asociado a la presencia de imágenes nodulares ovoideas en su interior, algunas en porción declive y que se movilizan con el cambio de posición. Resto de vía aérea sin alteraciones evidentes. No se observan imágenes de condensación ni nódulos mayores de 4mm. Bandas atelectásicas basales izquierdas. Vasos mediastínicos de trayecto y calibre normal. Pericardio y superficies pleurales sin alteraciones. Corazón de tamaño normal. No se observa linfonodos mediastínicos mayores de 10mm. Esqueleto torácico sin lesiones de aspecto destructivo ni infiltrativas. Pequeña hernia hiatal por deslizamiento.

IMPRESIÓN DIAGNÓSTICA:
Bronquiectasias del lóbulo medio con hallazgos sugerentes de colonización fúngica. Hernia hiatal.